TOMOGRAFÍA COMPUTADA DE TÓRAX

HALLAZGOS:
Tráquea aérea y vía aérea principal permeable, de calibre conservado. Pulmones adecuadamente insuflados. No se observan focos de condensación pulmonar. No hay signos de derrame pleural o neumotórax. Pequeño nódulo en vidrio esmerilado de 3 mm, periférico, en el segmento apical del lóbulo superior derecho. Pequeño nódulo de 2 mm en el segmento anterior del lóbulo superior derecho. Quiste de 4 mm en el segmento anterior del lóbulo superior izquierdo. Tenues opacidades reticulares subpleurales en la periferia del aspecto posterior de ambos lóbulos inferiores, que no desparecen en prono. Cámaras cardiacas de tamaño dentro de rangos normales. No hay derrame pericárdico. Grandes vasos mediastínicos de trayecto y calibre normal. No se observan adenopatías. Tiroides aumentada de tamaño, de estructura heterogénea. Lesiones hipodensas hepáticas ovaladas de hasta 6 cm en el segmento VII y otras de dos de 3,6 y 4,5 cm en el mismo segmento. Otra de 3,5 cm en el segmento VIII.

IMPRESIÓN:
Pequeños nódulos pulmonares de aspecto indeterminado. Tenues opacidades reticulares pulmonares periféricas posteriores, que pueden corresponder a enfermedad intersticial en etapa inicial. Tiroides aumentada de tamaño. Puede ser mejor evaluada con ultra sonido. Lesiones focales hepáticas hipodensas que se sugiere estudiar en forma dirigida.